INFORME DE TC DE TÓRAX
HALLAZGOS: Árbol traqueo-bronquial principal permeable. Pulmones adecuadamente insuflados, sin imágenes de condensación ni nódulos. Superficies pleurales y pericardio sin alteraciones. Corazón de tamaño normal. Grandes vasos mediastínicos de trayecto y calibre normales. No se observan linfonodos mediastínicos aumentados de tamaño. Esqueleto torácico sin lesiones traumáticas ni infiltrativas evidentes. Reservorios e implantes mamarios bilaterales. Reservorio de quimioterapia en región pectoral derecha con extremo distal en aurícula derecha. Linfonodos en cadenas mamarias internas de hasta 7 mm, estables.
IMPRESIÓN: Sin evidencia de diseminación torácica actual.